Tomografía computada de tórax
Descripción de hallazgos: Al comparar con estudio anterior ha aumentado el compromiso pulmonar, con leve mayor tamaño de las opacidades en vidrio esmerilado, algunas de morfología nodular peribroncovascular y mayor extensión de las imágenes de ocupación del espacio aéreo de predominio basal posterior, que se asocian a dilatación bronquial. No se han agregado focos de relleno alveolar o nódulos. No se observa derrame pleural. Grandes vasos del mediastino y corazón sin cambios. No se observa derrame pericárdico. Linfonodos hiliares y mediastínicos de tamaño normal.
Impresión: Enfermedad pulmonar intersticial asociada a colagenopatía con evidencias de leve mayor compromiso que en estudio previo.